Hallazgos: Árbol traqueo-bronquial principal permeable. Pulmones adecuadamente insuflados, sin imágenes de condensación ni nódulos sospechosos. Leve enfisema de predominio paraseptal apical bilateral, mayor a derecha. Tenue retículo y vidrio esmerilado subpleural mayor en zona dependiente que persiste en prono. Se observan algunos que los distales dilatados en el hemitórax derecho. No se observa panalización o signos de atrapamiento aéreo. Superficies pleurales y pericardio sin alteraciones. Corazón de tamaño normal. Grandes vasos mediastínicos de trayecto normal. Tronco de arteria pulmonar de 32 mm de diámetro. Linfonodos mediastínicos paratraqueales derechos, prevasculares y perihiliares izquierdos levemente aumentados de tamaño. El mayor de ellos de 11 mm de diámetro. Esqueleto torácico sin lesiones infiltrativas ni traumáticas evidentes. Quiste renal derecho.
Impresión diagnóstica: Enfisema pulmonar. Signos de enfermedad pulmonar intersticial inicial, con algunos elementos de fibrosis. Linfonodos mediastínicos levemente aumentados de tamaño. Aumento de calibre de la arteria pulmonar. Se sugiere controlar y eventualmente considerar estudio histológico.